INFORME DE TC DE TÓRAX

DESCRIPCIÓN DE HALLAZGOS:
Masa mediastinica subcarinal de 7 x 5 x 5 cm, con extensión hacia caudal en situación paraaórtica. Infiltra el parénquima pulmonar del LID y pleura. Probablemente invade el esófago con el cual no presenta un claro plano de clivaje, engloba la vena ácigos, comprime la aurícula izquierda y contacta la aorta descendente. Caudal a ella se observa una masa paravertebral de 3,5 x 4 cm que infiltra pleura y pilar diafragmatico. Árbol tráqueo-bronquial principal permeable. Grandes vasos mediastínicos de trayecto y calibre normales. Escasas placas ateromatosas aórticas. Parénquima pulmonar con moderado enfisema paraseptal difuso, mayormente en lóbulos superiores. No se observan focos de condensación. No se observa derrame pleural. Linfonodos mediastínicos de tamaño levemente aumentado, menores de 10 mm. Adenopatía hiliar derecha de 9 mm. Corazón de tamaño normal. Sin derrame pericárdico.

IMPRESIÓN:
Masa mediastínica posterior, con compromiso pulmonar y pleural derecho. Moderado enfisema pulmonar.